TC DE TÓRAX

HALLAZGOS:
Examen técnicamente adecuado, con buena opacificación de la arteria pulmonar y sus ramas. No se observan defectos de llene en el árbol arterial pulmonar compatibles con trombos. Tronco de la arteria pulmonar de 22mm de diámetro. Corazón aumentado de tamaño, a expensas de la aurícula y ventrículo izquierdos, con relación VD/VI < 1. Grandes vasos mediastínicos sin alteraciones. Se aprecian placas ateromatosas calcificadas en aorta y en el origen de los grandes vasos supraaorticos. No se observan linfonodos mediastínicos aumentados de tamaño. Pericardio sin alteraciones. Árbol traqueo-bronquial principal permeable. Pulmones adecuadamente insuflados, sin imágenes de condensación. Se observa engrosamiento del intersticio axial y periférico, asociado a opacidades en vidrio esmerilado bilaterales y difusas, algo más predominantes a nivel central y en las porciones declives, asociado a leve derrame pleural bilateral. Imágenes sugerentes de leve enfisema centrolobulillar, de predominio en los segmentos superiores de los lóbulos inferiores y en los lóbulos superiores. Esqueleto torácico sin lesiones. Incidentalmente se aprecia nódulo hipodenso tiroideo izquierdo, que mide 18 mm de diámetro mayor.

IMPRESIÓN:
Examen sin evidencias de tromboembolismo pulmonar. Signos de edema pulmonar agudo, asociado a leve derrame pleural bilateral. Leve enfisema centrolobulillar, de predominio apical. Cardiomegalia, a expensas de las cavidades izquierdas. Ateromatosis parietal calcica aortica y en el origen de los grandes vasos supraaorticos. Nódulo tiroideo izquierdo, que se sugiere evaluar con ecografía.